DESCRIPCIÓN DE HALLAZGOS: Adecuada opacificación del tronco arteria pulmonar y sus ramas. No se identifican defectos de lleno sugerentes de trombos. Aumento de calibre del tronco arterial pulmonar mide 39 mm. Resto de los grandes vasos mediastínicos permeables y de calibre normal. Placas ateroma cálcicas en arco y troncos supraaórticos, aorta ascendente y descendente. Calcificaciones coronarias. Corazón aumentado de tamaño, con dilatación de cavidades derechas y rectificación del septum interventricular. Calcificaciones planos valvulares aórtico y mitral. No se observa derrame pericárdico. Reflujo del medio de contraste a las venas hepáticas. Leve derrame pleural derecho. Adenopatía paratraqueal derecha de 13 mm, posiblemente en contexto congestivo. No se observan otras adenopatías mediastínicas, hiliares ni axilares. Engrosamiento septal liso de predominio en ápices y ambas bases, asociado a una áreas parcheadas de vidrio esmerilado, de aspecto congestivo. No se observan focos de condensación ni nódulos sospechosos. Tiroides de tamaño aumentado. Algunos signos de daño hepático crónico. Esplenomegalia. Líquido libre peritoneal en porciones visibles del abdomen. Aumento de la densidad de las plataformas vertebrales, configurando el signo de camiseta de rugby.
IMPRESIÓN DIAGNÓSTICA: Sin evidencia de TEP. Signos de sobrecarga ventricular derecha e hipertensión pulmonar. Signos de edema pulmonar asociado a leve derrame pleural derecho. Ateromatosis aortocoronaria. Bocio tiroideo. Los hallazgos en relación a los cuerpos vertebrales impresionan estar en contexto de hiperparatiroidismo secundario (ERC).